Descripción de hallazgos:
Árbol traqueo-bronquial principal permeable. Opacidades de aspecto cicatricial apical bilateral. No se observan focos de condensación o nódulos pulmonares. Superficies pleurales y mediastínicas sin alteraciones. Corazón de tamaño normal. Grandes vasos mediastínicos de calibre y trayecto normales. El tronco de la arteria pulmonar mide 23 mm. La aorta ascendente mide 35 mm y la descendente mide 21 mm de diámetro presenta pequeñas placas ateromatosas calcificadas en su pared. Leve dilatación de arterias bronquiales. No se observan linfonodos mediastínicos aumentados de tamaño. Quiste tiroideo derecho de 28 x 35 mm de diámetro. Esqueleto torácico sin lesiones.

Impresión diagnóstica:
Leves cambios cicatriciales apicales. Quiste tiroideo derecho.